Tomografía computada de tórax
Antecedentes: Neoplasia en estudio.
Hallazgos: Artefacto de movimiento respiratorio, lo que limita el examen. Vía aérea principal permeable. Engrosamiento parietal bronquial difuso e impactaciones mucosas distales. No se observa imágenes de condensación ni nódulos pulmonares sospechosos. Opacidad en banda retráctil en segmento posterior del lóbulo superior derecho, asociada a algunas bronquiectasias y calcificaciones amorfas en su interior, de probable origen secuelar cicatricial. Trazas de enfisema centroacinar. Leve mosaico pulmonar bilateral, con algunas áreas de menor densidad y menor calibre de los vasos pulmonares. No se observa derrame pleural, pericardio fino. Corazón de tamaño aumentado, con dilatación de cámaras derechas y aurícula izquierda. Grandes vasos mediastínicos permeables, aorta torácica elongada. El tronco de la arteria pulmonar mide 34 mm de diámetro. Difusa ateromatosis aorto-coronaria. No se observa linfonodos mediastínicos aumentados de tamaño., algunos derechos calcificados. Dilatación esofágica difusa, mayor en su tercio medio de hasta 40 mm de diámetro, con contenido líquido en su interior. Marcapasos pectoral izquierdo con electrodos en orejuela derecha y tercio apical del VD. Fractura por aplastamiento y esclerosis del cuerpo vertebral de T6, espondilosis dorsal. No se observan lesiones destructivas en el esqueleto torácico. Cambios degenerativos acentuados glenohumerales derechos.
Impresión: Dilatación de arteria pulmonar. Dilatación esofágica. Difusa ateromatosis aortocoronaria. Fractura por aplastamiento de cuerpo vertebral T6. Cardiomegalia.